INFORME DE TC DE TÓRAX
HALLAZGOS: Árbol tráqueo-bronquial principal permeable. Grandes vasos mediastínicos de trayecto y calibre normal. Focos de vidrio esmerilado en ambos campos pulmonares con predominio bibasal con algunos de ellos en el lóbulo superior derecho que impresionan de aspecto contuso e imágenes de retículo bibasal hipoventilatorias. Enfisema paraseptal y centro acinar de moderada cuantía. Mínimo neumotórax apical derecho. No visualizo imágenes de condensación. No se observa derrame pleural. No se observa linfonodos mediastínicos aumentados de tamaño. Corazón de tamaño normal. Fracturas costales en arcos anteriores de la primera, segunda y tercera costilla a derecha con cabalgamiento de fragmentos en esta última asociado a enfisema subpleural subcutáneo a nivel cervical bajo.
IMPRESIÓN: Fracturas costales múltiples en arco anterior de primeras segunda y tercera costilla derecha según lo descrito. Mínimo neumotórax apical derecho. Moderado enfisema pulmonar. Signos de contusión pulmonar